Tomografía computada de tórax
Hallazgos: Examen técnicamente adecuado, con buena opacificación de la arteria pulmonar y sus ramas. Se observa defecto de llene compatible con trombo ubicado a nivel de la rama segmentaria de los segmentos basal lateral, basal posterior derechos, y rama lingular izquierda. Se observan defectos de llene en ramas subsegmentarias de segmentos basales de ambos lóbulos inferiores. Tronco de la arteria pulmonar de 20 mm de diámetro. Cámaras cardiacas de tamaño conservado, con relación VD/VI menor a 1. Grandes vasos mediastínicos sin alteraciones. No se observan linfonodos mediastínicos aumentados de tamaño. Superficies pleurales y pericardio sin alteraciones. Árbol traqueo-bronquial principal permeable. Pulmones adecuadamente insuflados, sin imágenes de condensación. Como variante anatómica se observa una cisura accesoria en lóbulo inferior derecho y superior izquierdo. Pequeño nódulo pulmonar subpleural de 5 m ubicado en segmento superior de lóbulo inferior derecho, de contornos bien definidos, no calcificado y homogéneo.
Impresión: Hallazgos compatibles con tromboembolismo pulmonar sin signos de sobrecarga ventricular derecha. Pequeño nódulo pulmonar derecho de naturaleza indeterminada.